Tomografía computada de tórax
Descripción de hallazgos: Artefacto de movimiento respiratorio, lo que degrada la calidad de la imagen. Vía aérea principal permeable. Extensos focos de condensación que comprometen el lóbulo superior y el lóbulo inferior del pulmón derecho. Densidades nodulares centrolobulillares, algunas con disposición en árbol en brote en los segmentos anterior y posterior del lóbulo superior derecho. Opacidades en vidrio esmerilado difusas en el pulmón izquierdo, mayor en el lóbulo superior. Fenómenos atelectásicos en el lóbulo medio. Derrame pleural bilateral, moderado a derecha y leve a izquierda, con densidad de líquido. Pequeña imagen densa en la periferia del lóbulo inferior izquierdo, inespecífica. Grandes vasos mediastínicos de trayecto conservado, con placas de ateroma calcificadas parietales aórticas y en tronco supraórticos. Corazón levemente aumentado de tamaño. Calcificaciones en arterias coronarias. Signos de revascularización miocárdica. Catéter supraclavio derecho con extremo en vena cava superior. Linfonodos mediastínicos de hasta 10 mm. Alambres de cerclajes esternal con fractura de la primera asa. Electrodos epicárdicos. Fracturas costales bilaterales de aspecto antiguo.
Impresión: Hallazgos compatibles con neumonia multifocal. Derrame pleural bilateral, mayor a derecha. Ateromatosis cálcica aórtica, de troncos supraaórticos y de arterias coronarias. Cardiomegalia.